TC de tórax

Hallazgos:
Se identifica varios nódulos pulmonares de distintos tamaños, el de mayor de ellos en el segmento apical del lóbulo superior derecho de aproximadamente 10 mm de diámetro. No se observa linfonodos mediastínicos aumentados de tamaño. Cámaras cardiacas de tamaño dentro de rangos normales. Prótesis valvular aórtica y mitral. No se observa derrame pleural. No se observa derrame pericárdico.

Impresión:
Nódulos pulmonares bilaterales compatibles con metástasis.